HALLAZGOS:
Examen técnicamente adecuado, con buena opacificación de la arteria pulmonar y sus ramas principales. No se identificaron defectos de llene sugerentes de trombos en el árbol arterial pulmonar. Arteria pulmonar de 27 mm. Corazón de tamaño normal, con relación VD / VI menor de 1. Ateromatosis cálcica aortocoronaria y de troncos vasculares supraaórticos. Tráquea y bronquios de calibre normal, permeables. Se ha retirado tubo endotraqueal. No se identifican áreas de condensación. Se han resuelto las atelectasias de ambos lóbulos inferiores, sólo persistiendo escasas opacidades en el aspecto posterior ambos lóbulos inferiores por hipoinsuflación. Se ha resuelto el derrame pleural bilateral. No se identifican adenopatías en mediastino. Se ha retirado catéter central yugular derecho. Sonda cursando por esófago torácico, con extremo distal infradiafragmático. Pequeña hernia hiatal No se han agregado lesiones óseas destructivas.

IMPRESIÓN:
Examen sin evidencia tromboembolismo pulmonar. Resolución del derrame pleural y de las atelectasias bibasales. Resto sin variación.